TC DE TÓRAX

HALLAZGOS:
Árbol traqueo-bronquial principal permeable. No se identifican imágenes de condensación. Nódulos pulmonares sólidos de 5-6 mm del segmento apicoposterior del LSI (Imagen 141), segmento lateral de LM (Imagen 311) y segmento basal anterior del LID (Imagen 200), sin cambios significativos. No han aparecido nuevos nódulos pulmonares. Leve enfisema centrolobulillar de predominio en lóbulos superiores. Atelectasias subsegmentarias bibasales. Superficies pleurales y pericardio sin alteraciones. Corazón de tamaño normal. Arteria pulmonar aumentada de calibre, mide 31 mm. Origen de la arteria carótida común izquierda desde el tronco arterial braquiocefálico derecho. No se observan linfonodos mediastínicos aumentados de tamaño. Esqueleto torácico sin lesiones infiltrativas. Marcapasos en región pectoral izquierda con electrodos continuos, discurriendo por la vena cava superior izquierda persistente, hacia el VD y AD. Nódulos tiroideos parcialmente calcificados, sin cambios.

IMPRESIÓN:
Nódulos pulmonares bilaterales de naturaleza indeterminada, estables respecto a estudios previos. Leve dilatación de la arteria pulmonar. Resto del estudio sin cambios significativos.